Informe de TC de tórax
Hallazgos: Examen técnicamente adecuado, con buena opacificación de la arteria pulmonar y sus ramas. Se identifica un defecto de llene central en la arteria segmentaria basal posterior del lóbulo inferior derecho, la que se encuentra dilatada, compatible con trombo. No se reconoce otros defectos de llene en el resto del árbol arterial pulmonar evaluado. Tronco de la arteria pulmonar de 27 mm de diámetro. Cámaras cardiacas de tamaño conservado, con relación VD/VI < 1. Grandes vasos mediastínicos sin alteraciones. No se identifica dilatación de las arterias bronquiales. No se observan linfonodos mediastínicos aumentados de tamaño. Superficies pleurales y pericardio sin alteraciones. Árbol traqueo-bronquial principal permeable. Múltiples focos de condensación parcheados bilaterales, con atenuación en vidrio esmerilado perifericos, de predominio en lóbulo superior derecho. Engrosamiento septal liso bibasal. Esqueleto torácico sin lesiones. Incidentalmente se identifica un cálculo renal derecho menor de 5 mm, no obstructivo.
Impresión: Tromboembolismo pulmonar agudo segmentario basal derecho, sin signos de sobrecarga ventricular derecha. Múltiples focos de condensación con atenuación en vidrio esmerilado periférico y engrosamiento septal, sugerente de hemorragia alveolar. Nefrolitiasis derecha, no obstructiva.